Tomografía computada de tórax

Descripción de hallazgos:
Árbol traqueo-bronquial principal permeable. Pulmones sin imágenes de condensación ni nódulos sospechosos. Superficies pleurales y pericardio sin alteraciones. Corazón de tamaño normal. Grandes vasos mediastínicos de trayecto y calibre normales. No se observan linfonodos mediastínicos aumentados de tamaño. Esqueleto torácico sin lesiones agresivas. Se ha instalado reservorio de quimioterapia en región pectoral derecha, con extremo distal en vena cava superior.

Impresión:
Examen sin evidencia de diseminación torácica de primario conocido.